TC de tórax

Hallazgos:
Árbol traqueo-bronquial principal permeable. Pulmones adecuadamente insuflados, con múltiples focos de condensación y vidrio esmerilado de distribución periférica, y en menor medida peribroncovascular, en todo en lóbulos, con mayor compromiso del lado derecho. Se observan algunas áreas de respeto subpleural en el LSD y en los segmentos superiores de los lóbulos inferiores. Superficies pleurales y pericardio sin alteraciones. Corazón de tamaño normal. Grandes vasos mediastínicos de trayecto y calibre normales. Pequeña adenopatía pretraqueal de 10 mm en su eje menor. Esqueleto torácico sin lesiones.

Impresión diagnóstica:
Focos de condensación y vidrio esmerilado periféricos, compatibles con patrón típico de neumonía por COVID 19.